TC de tórax
Hallazgos: Árbol tráqueo-bronquial principal permeable. Los focos de condensación cavitados, descritos en los segmentos superior del LII y basal anterior del LID en el examen previo, han disminuido significativamente de tamaño, actualmente corresponden a opacidades con broncograma aéreo, midiendo 14 y 12 mm, respectivamente. Opacidad nodular mal definida de hasta 9 mm en el segmento apicoposterior del LSI, sin cambios. Nódulos pulmonares de hasta 6 mm en el segmento apical del LSD y língula inferior, también sin cambios. Grandes vasos mediastínicos de trayecto y calibre normal. No se observa derrame pleural. No se observa linfonodos mediastínicos mayores de 10 mm. Corazón de tamaño normal. Barras y tornillos de fijación en columna dorsal, que producen artefacto de endurecimiento del haz. Hipoplasia del 7mo arco costal derecho.
Impresión: Resolución casi completa de los focos de condensación previamente descritos. Nódulos y opacidades nodulares pulmonares bilaterales sin cambios.